Hallazgos: Tráquea y bronquios permeables, de calibre normal. Parénquima pulmonar de estructura normal. Se observa un nódulo bilobulado de 12 mm en el plano cisural menor. Foco de condensación y atelectasia basal derecha, asociado a derrame pleural bilateral. Grandes vasos de trayecto normal. La aorta ascendente mide 36 mm. La descendente 29 mm. Calcificaciones parietales en el arco aórtico. El tronco de la arteria pulmonar mide 29 mm. Corazón aumentado de tamaño en forma global. Pericardio sin alteraciones. Esófago distendido y con contenido en su interior en toda su extensión, masa de aspecto infiltrante que obstruye la unión gastroesofagica. Linfonodos mediastínicos, hiliares y parietales de tamaño normal. Extensas calcificaciones parietales en el tronco braquiocefálico derecho, arteria carótida izquierda y arteria subclavia izquierda.
Impresión: Masa de aspecto neoplásico de union gastroesofagica. Nódulo cisural, posiblemente pleural, podria corresponder a implante. Condensación atelectásica basal derecha asociada a derrame pleural bilateral. Cardiomegalia. Extensa ateromatosis de troncos supraaorticos.